TC de tórax

Hallazgos:
Tráquea y bronquios de calibre normal, permeables. No se han agregado lesiones nodulares pulmonares ni áreas de condensación. No se observa derrame pleural. Corazón de tamaño normal. Arteria pulmonar y aorta de calibre conservado. No se han agregado adenopatías en mediastino. Reservorio quimioterapia pectoral derecho con extremo de catéter en vena cava superior. No se han agregado lesiones óseas destructivas. Esclerosis en arcos costales izquierdos sin cambios. Nódulo ovalado con densidad de tejido adiposo de 25 mm en los músculos de la pared torácica posterolateral derecha, posiblemente lipoma, sin cambios.

Impresión:
Examen sin evidencias de diseminación secundaria al tórax.